Tomografía computada de tórax
Hallazgos: Examen con artefacto movimiento, en estas condiciones. Aorta torácica y porción visible de aorta abdominal de calibre y trayecto conservados en todos sus segmentos. No se identifican imágenes de imagen. Ateromatosis aortocoronaria. Tronco de la arteria pulmonar de 26 mm de diámetro. Corazón aumentado de tamaño. Adenopatías hiliares y paratraqueales inferiores derechas aumentadas tamaño, de hasta 13 mm. Superficies pleurales y pericardio sin alteraciones. Tráquea y bronquios principales permeables. Pulmones hipoinsuflados, sin imágenes de condensación. Pequeños nódulos sólidos bien delimitados de hasta 7 mm en la língula y segmento anterior del lóbulo superior derecho, de morfología triangular que impresionan corresponder a linfonodos intrapulmonares. No se identifican otros nódulos mayores de 5 mm. Enfisema paraseptal y centroacinar de predominio en lóbulos superiores. Esqueleto torácico sin lesiones óseas de aspecto agresivo. En las porciónes visibles del abdomen se identifican granulomas calcificados esplénicos. El hígado presenta algunos cambios morfológicos de daño hepático crónico caracterizado por aumento de la amplitud las cisuras discreta nodularidad los bordes, a aumento del tamaño del lóbulo caudado.
Impresión diagnóstica: Adenopatías hiliares y mediastínicas, inespecíficas. Enfisema pulmonar. Ateromatosis aortocoronaria. Cardiomegalia. Signos de daño hepático crónico.